TC de tórax

Hallazgos:
Árbol traqueo-bronquial principal permeable. No se observa focos de condensación. Pequeños nódulos pulmonares derechos, el mayor de 6 mm en el segmento lateral del lóbulo medio. Superficies pleurales y pericardio sin alteraciones. Corazón de tamaño normal. Grandes vasos del trayecto y calibre normales. No se observa linfonodos mediastínicos aumentados de tamaño. Fractura por aplastamiento del cuerpo vertebral T10, en relación con una lesión esclerótica con componente osteolítico, expansiva, que se extiende a los elementos posteriores, especialmente a derecha. Pequeña imagen focal hepática hipodensa de 8 mm en el segmento IV a.

Impresión:
Fractura por aplastamiento asociado a lesión ósea mixta en cuerpo vertebral de T10. Considerar dentro de los diagnósticos diferenciales plasmocitoma v/s hemangioma . Se sugiere complementar estudio con RM de columna. Pequeños nódulos pulmonares derechos de naturaleza indeterminada. Lesión focal hepática de naturaleza indeterminada.